INFORME DE TC DE TÓRAX

HALLAZGOS:
Examen técnicamente adecuado, con buena opacificación de la arteria pulmonar y sus ramas. No se observan defectos de llene en el árbol arterial pulmonar compatibles con trombos. Tronco de la arteria pulmonar de 23 mm de diámetro. Cámaras cardiacas de tamaño conservado, con relación VD/VI < 1. Leve derrame pericárdico, sin cambios Grandes vasos mediastínicos sin alteraciones. No se observan linfonodos mediastínicos aumentados de tamaño. Leve derrame pleural bilateral, de discreta mayor cuantía. Árbol traqueo-bronquial principal permeable. Persisten algunas impactaciones mucosas en bronquios subsegmentarios del lóbulo medio, asociado a leve engrosamiento de la vía aérea periférica, sin cambios. Opacidades nodulares centrolobulillares y peribronquiales en el lóbulo medio y en el segmento apicoposterior del lóbulo superior izquierdo, de similar cuantía. Atelectasias basales posteriores bilaterales, sin cambios. Bandas atelectasias subsegmentarias en lóbulo medio y LII. Resto del estudio sin nuevos hallazgos de relevancia consignar.

IMPRESIÓN DIAGNÓSTICA:
Examen sin evidencias de tromboembolismo pulmonar. Nódulos centrolobulillares en lóbulo medio y LSI que impresionan de etiología inflamatoria, sin cambios. Atelectasias bibasales y leve derrame pleural bilateral. Leve derrame pericárdico. Esplenomegalia.